Tomografía computada de tórax
Hallazgos: Adecuado contraste de la arteria pulmonar y sus ramas. Dilatación y defectos de llene centrales en las ramas para los segmentos apical, anterior y posterior del lóbulo superior derecho, en la división de las ramas basales del lóbulo inferior derecho y en la rama para el lóbulo superior izquierdo, compatible con trombos. Tronco arterial pulmonar de calibre normal. Corazón de tamaño conservado, no se observa derrame pericárdico. Calcificaciones coronarias. Placas de ateroma parcialmente calcificadas aórticas y en el origen de los troncos supraaórticos. No se observa adenopatías. Muy pequeña hernia hiatal por deslizamiento. No se identifica derrame pleural. Vía aérea principal permeable. Bandas atelectásicas bibasales. No se observa focos de condensación. Nódulos sólidos de 9 y 7 mm en el segmento superior del lóbulo inferior derecho (imágenes 140 y 150) y en el segmento anterior del lóbulo superior derecho, de 4 mm. Esqueleto torácico sin lesiones infiltrativas.
Impresión: Tromboembolismo pulmonar lobar superior izquierdo y segmentario derecho, sin signos de sobrecarga ventricular derecha. Nódulos pulmonares derechos, de naturaleza indeterminada. Ateromatosis aórtica y coronaria.